TC de tórax

Descripción de hallazgos:
Árbol traqueobronquial principal permeable. Parénquima insuflado, sin imágenes de condensación. Nódulo de 5 mm en lóbulo inferior derecho (img 170). Mínimo enfisema pulmonar. Escasas opacidades en vidrio limitado lobulillares, sugerente de bronquiolitis respiratoria. Corazón de y grandes vasos mediastino de configuración habitual, aorta descendente torácica tortuosa, no observo adenopatías mediastínicas. Ateroma parcialmente calcificado el arco y segmento descendente de la aorta torácica. No hay derrames pleural ni pericárdico. En la estructura ósea del tórax no observo lesiones destructivas.

Impresión diagnóstica:
Mínimo enfisema. Nódulo pulmonar de naturaleza indeterminada. Ateromatosis aórtica.